TC de tórax

Hallazgos:
El esófago torácico se presenta como es habitual colapsado, sin evidencias de engrosamiento parietal ni otras alteraciones a este método de estudio. No hay evidencia de compresión por masas o estructuras vasculares. En el mediastino no se observa adenopatías. Aorta y la arteria pulmonar son de calibre normal. Corazón de tamaño normal. No hay derrame pleural ni pericárdico. Árbol tráqueo-bronquial principal permeable. Extensas bronquiectasias cilíndricas en lóbulo inferior izquierdo, lóbulo superior derecho y língula. Áreas de menor densidad del parénquima pulmonar, que reflejan atrapamiento aéreo. Importante disminución de volumen del lóbulo superior derecho con aspecto de una atelectasia cicatricial, asociada a una bula a este nivel. Dos diminutos nódulos de 3 - 4 mm en el segmento lateral del lóbulo medio, no calcificado. No observo lesiones óseas. Los cortes que incluyen abdomen muestran una estenosis ateromatosa de al menos un 50% del diámetro del origen de la arteria mesentérica superior.

Impresión:
Examen sin evidencias de compresión esofágica. Atelectasia cicatricial del lóbulo superior derecho asociado a una bula a este nivel. Patrón pulmonar de bronquiolitis obliterativa. Estenosis de arteria mesentérica superior.